Tomografía computada de tórax

Hallazgos:
Tráquea y bronquios principales permeables. No se observan imágenes de condensación. Numerosos pequeños nódulos calcificados bilaterales, benignos. En el segmento lateral del lóbulo medio se observa un nódulo de 5 mm con calcificación periférica. Tenues imágenes parchadas en vidrio esmerilado periféricas, especialmente en lóbulos inferiores y lóbulo superior derecho. No se observa derrame pleural. No se observan linfonodos mediastínicos aumentados de tamaño. Corazón de tamaño normal. Pericardio sin alteraciones. Grandes vasos mediastínicos de trayecto y calibre normal.

Impresión diagnóstica:
Tenue vidrio esmerilado periférico bilateral, inespecífico, pudiera ser de origen inflamatorio. Resto del examen sin hallazgos de significado patológico específico.